Informe de TC de tórax
Hallazgos: Artefacto de movimiento respiratorio, que degrada la calidad de la imagen. Árbol tráqueo-bronquial principal permeable. Tubo endotraqueal situado a 41mm de la carina. Atelectasia parcial del lóbulo inferior izquierdo. Relleno alveolar periférico y atelectasias subsegmentarias en el lóbulo inferior derecho. Pequeñas opacidades alveolares en vidrio esmerilado en lóbulo superior y lóbulo inferior derechos, inespecíficas. Derrame pleural bilateral, laminar a derecha y leve a izquierda. No se observa neumotórax. Defecto de llene intraluminal central en ramas segmentarias y subsegmentarias basales de la arteria pulmonar del lóbulo inferior derecho. Grandes vasos mediastínicos de calibre normal. Corazón de tamaño normal. No se observa derrame pericárdico. Linfonodos mediastínicos de tamaño normal. Acuñamiento vertebral anterior de T7. Dos sondas enterales, con sus extremos distales infradiafragmáticos. Catéter venoso yugular derecho, con extremo distal en aurícula derecha.
Impresión: Tromboembolismo pulmonar segmentario y subsegmentario en lóbulo inferior derecho. Foco de relleno alveolar periférico y atelectasias subsegmentarias en lóbulo inferior derecho. Atelectasia parcial del lóbulo inferior izquierdo. Derrame pleural laminar derecho y leve a izquierda.